Tomografía computada de tórax

Hallazgos:
Menor volumen pulmonar derecho. Vía aérea principal permeable, con engrosamiento de las paredes bronquiales del lóbulo inferior derecho. Bandas parenquimatosas densas asociadas a bronquiolectasias por tracción y algunos fenómenos de retracción en el pulmón derecho, de aspecto cicatricial. Leve derrame pleural derecho y laminar a izquierda. Atelectasia parcial del lóbulo inferior derecho y atelectasia subsegmentarias basales izquierdas. No se observa neumotórax. Tronco de la arteria pulmonar de calibre conservado, con prominencia de las ramas pulmonares principales. Aorta torácica elongada, con extensas placas de ateroma parcialmente calcificadas y en troncos principales, con dilatación de su porción ascendente hasta 40 mm. Corazón de tamaño conservado, con aumento de grosor de las paredes del ventrículo izquierdo. Calcificaciones en arterias coronarias y en planos valvulares mitral y aórtico. Linfonodos mediastínicos e hiliares de tamaño normal.

Impresión diagnóstica:
Cambios de aspecto cicatricial pulmonares derechos. Leve derrame pleural derecho y laminar izquierdo asociado a atelectasia parcial del lóbulo inferior a derecha. Ateromatosis cálcica aórtica, de troncos supraaórticos y de arterias coronarias y dilatación de aorta ascendente. Hipertrofia ventricular izquierda.